TC de tórax
Descripción de hallazgos: Aorta ascendente, arco aórtico y descendente en su segmento torácico de calibre normal, permeable. Placas de ateroma calcificados en el arco aórtico y aorta descendente sin estenosis significativa. Troncos arteriales supraaórticos de calibre normal, permeables, con pequeña placas de ateroma calcificado en el tronco braquiocefálico derecho. Arteria pulmonar de calibre normal, mide hasta 26 mm de diámetro máximo. No se identifican defectos de llene endoluminales compatibles con trombos. La relación ventrículo derecho - ventrículo izquierdo es menor a 1 y no se observa desviación del tabique interventricular hacia la izquierda. Corazón de tamaño normal. no se observa derrame pericardico. Árbol tráqueo-bronquial principal de calibre normal y permeable. Pulmones bien insuflados, sin condensación ni nódulos. No hay derrame pleural ni neumotórax. No se observa linfonodos mediastínicos mayores a 10 mm.
Impresión: Examen negativo para síndrome aórtico agudo y para tromboembolismo pulmonar.